TOMOGRAFÍA COMPUTADA DE TÓRAX
DESCRIPCIÓN DE HALLAZGOS: Bronquio del segmento posterior del lóbulo superior derecho ocluido, asociado a cicatriz retráctil subsegmentaria, sin cambios. Resto de árbol traqueo bronquial sin alteraciones. Grandes vasos mediastínicos de trayecto y calibre normal. Pulmones bien insuflados, sin imágenes de condensación ni nódulos. Ya no son visibles focos en vidrio esmerilado. No se observa derrame pleural. No se observa linfonodos mediastínicos aumentados de tamaño. Corazón de tamaño normal. Catéter de reservorio de quimioterapia con extremo distal en vena cava superior. Esófago yeyuno anastomosis.
IMPRESIÓN: Banda atelectásica subsegmentaria en el segmento posterior del LSD de aspecto cicatricial.